TC de tórax

Hallazgos:
Artefacto de movimiento. Vía aérea central principal permeable. No se identifican focos de condensación ni nódulos pulmonares sospechosos. Superficies pleurales y pericardio sin alteraciones. Grandes vasos mediastínicos permeables, de calibre y trayecto conservados. Aorta torácica de calibre normal, con algunas calcificaciones en el arco. Corazón de tamaño normal. Calcificaciones coronarias. Linfonodos mediastínicos menores de 10 mm. Esqueleto torácico sin lesiones agresivas evidentes. Cambios degenerativos en columna dorsal. Varices periesofágicas.

Impresión:
Ateromatosis aórtica y coronaria. Varices periesofágicas.